TC de tórax

ANTECEDENTES CLINICOS: Neoplasia diseminada, estudio de lesión primaria. HALLAGOS: Tráquea y bronquios principales permeables. Valoración del parénquima pulmonar limitada por artefacto de movimiento respiratorio, en estas condiciones se reconoce la presencia de varios nódulos peri bronquiales, y subpleurales en ambos campos, el de mayor tamaño en el lóbulo superior izquierdo, mide 7 mm. Adenopatías mediastínicas para traqueales , supra aórticas, subcarinales y en ambos hilios pulmonares, la adenopatía de mayor tamaño corresponde a un ganglio de 17 mm para traqueal alto derecho. Engrosamiento leve y calcificaciones en superficies pleurales bilaterales, con derrame laminar del espacio pleural izquierdo. Adenopatía supra clavicular izquierda de 20 mm. Compromiso difuso del esqueleto torácico, por lesiones mixtas de predominio lítico. Corazón levemente aumentado de tamaño. Vasos del mediastino de calibre y trayecto normales. Calcificaciones aórticas.

Impresión:
Compatible con enfermedad neoplásica diseminada con abundantes adenopatías mediastínicas cervicales bajas supra claviculares, y múltiples nódulos pulmonares de pequeño tamaño que por su distribución podrían corresponder a linfonodos intra pulmonares aumentados de tamaño. Compromiso esquelético difuso ya conocido. Placas pleurales calcificadas sugerentes de enfermedad pleural por exposición al asbesto, leve derrame pleural izquierdo. Ateromatosis aórtica.